HALLAZGOS: Se obtuvo una representación adecuada del territorio arterial pulmonar con la inyección de contraste endovenoso. Engrosamiento de septos inter lobulillares e intersticio peri bronco vascular. El tronco de la arteria pulmonar mide 4 cm, no se encontró defectos de llene que sugieran presencia de tromboembolismo siendo evaluable hasta el nivel segmentario. El parénquima pulmonar no se observa áreas de condensación ni signos de infarto pulmonar, extenso compromiso difuso caracterizado por áreas de panalización, bronquiectasias y bronquiolectasias por tracción, de distribución preferente cortical y en lóbulos inferiores asociada a disminución de volumen pulmonar. Aorta torácica de calibre normal con placas ateromatosas mixtas del arco. Tronco supra aórticos permeables, de calibre normal. Corazón de tamaño aumentado por dilatación del ventrículo derecho, con rectificación del tabique intra ventricular. No hay derrame pericárdico. Glándula tiroides aumentada de tamaño.
IMPRESIÓN: Enfermedad pulmonar difusa, con fibrosis, de patrón consistente con UIP. Leve engrosamiento de septos inter lobulillares que puede reflejar edema intersticial. Signos de hipertensión pulmonar y sobre carga del ventrículo derecho.